TOMOGRAFÍA COMPUTADA DE TÓRAX
HALLAZGOS: Al igual que en el estudio previo se verifica la presencia de una gran masa mediastínica y en el hilio pulmonar derecho, que determina estenosis significativa del bronquio interlobar derecho, a la vez atelectasia del lóbulo medio, sus dimensiones no han variado significativamente. Persiste masa pulmonar del lóbulo superior derecho y signos de linfangitis carcinomatosa de ese campo pulmonar sin variación. Moderado derrame pleural derecho, estable. Múltiples nódulos de pequeño tamaño en el campo pulmonar izquierdo, sin variación. Persiste un foco con opacidad en vidrio esmerilado en el vértice pulmonar izquierdo pero se ha agregado otro foco en el segmento ápico posterior de este mismo lóbulo que no era visible en el examen previo. Segmentos explorables de la aorta y la arteria pulmonar de calibre normales. Derrame pleural izquierdo de leve cuantía. No hay lesiones pulmonares cavitadas.
IMPRESIÓN DIAGNÓSTICA: Control de neoplasia diseminada, que muestra estabilidad de la masa del lóbulo superior derecho, masas de adenopatías confluentes mediastínica e hiliar derecha así como signos de linfangitis y pequeños nódulos del campo pulmonar izquierdo. Aparición de foco en vidrio esmerilado en el lóbulo superior izquierdo, probablemente de origen infeccioso. Resto sin variación significativa.